Hallazgos:
Árbol traqueo-bronquial principal permeable. Pequeño foco de atenuación en vidrio esmerilado en la periferia del segmento Pulmones adecuadamente insuflados, sin imágenes de condensación ni nódulos mayores de 3 mm. Atelectasias subsegmentarias bibasales. Superficie pleural lisa, no se observa derrame pleural. Corazón de tamaño normal. No se observa derrame pericárdico. Grandes vasos mediastínicos permeables. No se observan adenopatías hiliares o mediastínicas. Esqueleto torácico sin evidencia de lesiones óseas traumáticas ni destructivas. Imagen hepática hipodensa de 12 mm en su eje mayor, en el segmento VI, que impresiona como un quiste.

Impresión:
No se observan nódulos ni masas sospechosos de diseminación de primario conocido en el tórax. Lesión hepática hipodensa del segmento hepático VI, que impresiona como un quiste.